DESCRIPCIÓN DE HALLAZGOS: Se logra adecuada opacificación de arteria pulmonar y sus ramas segmentarias.No se observa defectos de llene luminales sugerentes de trombos. Arteria pulmonar de calibre normal, mide 24 mm a nivel de la bifurcación. Cámaras cardiacas de tamaño normal, sin desviación septal y relación VD/VI menor a 1. Mínimo derrame pericardico. Grandes vasos mediastínicos de calibre normal. Como variante de la normalidad, presenta arteria subclavia derecha aberrante. Árbol tráqueo-bronquial principal permeable. Pulmones bien insuflados. Derrame pleural bilateral de leve cuantía, de predominio derecho, con atelectasia pasiva de ambos segmentos basales posteriores. No se observa neumotórax. No se observa linfonodos mediastínicos aumentados de tamaño.
IMPRESIÓN DIAGNÓSTICA: Examen sin evidencias de tromboembolismo pulmonar. Leve derrame pleural bilateral, con atelectasia pasiva de segmentos basales.